INFORME DE TC DE TÓRAX

DESCRIPCIÓN DE HALLAZGOS:
Árbol traqueo bronquial principal permeable, con calcificaciones en cartílagos traqueales. Distorsion y trayecto tortuoso de los bronquios segmentarioa bilateral asociado a engrosamiento de sus paredes. El pulmón izquierdo se ve disminuido de volumen y con menor densidad vascular, compatible con bronquiolitis obliterativa, . En parénquima pulmonar hay múltiples focos de consolidación periféricos retractiles, mayor en ápice derecho y base izquierda, algunos de estos con densidad en vidrio esmerilado. Atelectasia cicatrizal del segmento superior del LII. Opacidades centrolobulillares en LM y LID Engrosamiento liso de los septos interlobulillares de predominio ensegmentos basales del LID. No hay derrame pleural. Corazón de tamaño normal. Dilatación del tronco pulmonar de hasta 32 mm. Resto de los grandes vasos mediastínicos de trayecto y calibre normal, con calcificaciones parietales en vasos supraaórticos, arco aórtico y arterias coronarias. Linfonodos mediastínicos de tamaño normal, ganglios pretraqueales derechos y subcarinales calcificados. Esqueleto torácico sin alteraciones.

IMPRESIÓN:
Patrón de relleno alveolar multifocal y opacidades centrolobulillares agrupadas, plantea como primera posibilidad etiología infecciosa, diagnostico diferencial con neumonía eosinofila o menos probable neoplasia. Signos de hipertensión pulmonar. Ganglios mediastinicos calcificados, signos de bronquiolitis obliterativa y atelectasia cicatrizal segmentaria en campo pulmonar izquierdo, sugieren enfermedad granulomatosa antigua.